Informe de TC de tórax
Hallazgos: Tráquea y árbol bronquial principal de configuración normal. El nódulo sólido en el segmento anterior del lóbulo superior izquierdo ha desaparecido. Nódulos calcificados sin cambios respecto a TC previo No se observan áreas de condensación ni cavitaciones en parénquima pulmonar. No hay signos de neumotórax ni derrame pleural. Aorta torácica, arteria pulmonar y tronco supraaórticos de configuración normal. No se identifican adenopatías mediastínicas. Corazón de tamaño normal. No se identifica derrame pericárdico. En cortes abdominales bajos se identifica calcificación en el lóbulo hepático izquierdo de 9 mm.
Impresión diagnóstica: El nódulo pulmonar del segmento anterior del lóbulo superior izquierdo ha desaparecido. Nódulos pulmonares calcificados sin cambios.